INFORME DE TC DE TÓRAX

HALLAZGOS:
Examen técnicamente adecuado, con buena opacificación de la arteria pulmonar y sus ramas. No se observan defectos de llene en el árbol arterial pulmonar compatibles con trombos. Tronco de la arteria pulmonar de 24 mm de diámetro. Cámaras cardiacas de tamaño conservado, con relación VD/VI < 1. Grandes vasos mediastínicos sin alteraciones. Múltiples placas de ateroma parcialmente calcificadas aórticas y troncos supraaórticos. La de mayor tamaño es hipodensa, se ubica 1 cm previo a la emergencia del tronco celíaco y determina una estenosis de un 30% aproximadamente. No se observan linfonodos mediastínicos aumentados de tamaño. Superficies pleurales y pericardio sin alteraciones. Árbol traqueo-bronquial principal permeable. Pulmones adecuadamente insuflados, sin imágenes de condensación ni nódulos. Escasas atelectasias subsegmentarias basales derechas. Esqueleto torácico sin lesiones traumáticas ni infiltrativas evidentes. Cambios degenerativos multisegmentarios de la columna dorsal.

IMPRESIÓN:
Examen sin evidencias de tromboembolismo pulmonar. Ateromatosis aórtica y de vasos supraaórticos.